Tomografía computada de tórax
Hallazgos: Árbol traqueo-bronquial principal permeable. Pequeño traqueocele posterolateral derecho. Pulmones adecuadamente insuflados, sin imágenes de consolidación ni nódulos. Superficies pleurales y pericárdica sin alteraciones. Corazón de tamaño normal. Grandes vasos mediastínicos de trayecto y calibre normales. No se observan linfonodos mediastínicos aumentados de tamaño Esqueleto torácico sin lesiones traumáticas ni infiltrativas evidentes Leve espondilosis dorsal.
Impresión: Examen sin evidencias de diseminación secundaria